TOMOGRAFÍA COMPUTADA DE TÓRAX

DESCRIPCIÓN DE HALLAZGOS:
Árbol traqueo bronquial principal permeable. Densidades lineales de aspecto cicatricial en ambos ápices. Atelectasia subsegmentaria en segmento superior y posterior del lóbulo inferior derecho, asociado a bronquiectasias y bronquielectasias por tracción. No se observan imágenes de condensación. Pequeños nódulos pulmonares de 7 mm en lóbulo medio (imagen 91) y de 5 mm en segmento superior del lóbulo inferior izquierdo (imagen 80), este último calcificado. Superficies pleurales y pericardio sin alteraciones. Corazón aumentado de tamaño. Marcapaso en pared torácica izquierda, con electrodos en ventrículo derecho y aurícula izquierda. Dilatación de aorta ascendente, mide hasta 40 mm. Dilatación del tronco de la arteria pulmonar, mide hasta 37 mm. Calcificaciones parietales en arco aórtico, troncos supraaórticos, aorta descendente y arterias coronarias. Linfonodos mediastínicos paratraqueales y aorta pulmonares de hasta 5 mm. Cambios degenerativos en columna dorsal.

IMPRESIÓN:
Examen sin hallazgos de diseminación de su patología de base. Pequeño nódulo pulmonar en lóbulo medio, de aspecto indeterminado. Pequeño nódulo pulmonar calcificado en segmento superior del lóbulo inferior izquierdo, de aspecto benigno. Dilatación de aorta ascendente. Aumento de calibre del tronco de la arteria pulmonar, pudiera estar en contexto de hipertensión pulmonar. Ateromatosis cálcica aorto-coronaria.